DESCRIPCIÓN DE HALLAZGOS:
Masa centrada en los segmentos posterior y apical del lóbulo superior derecho que mide 57 x 45 x 70 mm en su eje transverso, anteroposterior y cefalocaudal respectivamente, con un realce heterogéneo tras la administración del medio de contraste, con centro hipodenso de aspecto necrótico y que determina amputación del bronquio y ramas arteriales para el lóbulo superior derecho, en su parte caudal se extiende al hilio pulmonar hasta el nivel de la carina, además rodea la porción proximal del bronquio intermedio y de la arteria interlobar derecha y contacta parte del cayado de la vena ácigos. Leve engrosamiento septal liso en el lóbulo superior derecho y lóbulo medio. Enfisema paraseptal leve. Focos de vidrio esmerilado lobulillares subpleural en el segmento anterior del lóbulo superior izquierdo y en la língula de hasta 12 mm. Engrosamiento difuso de las paredes bronquiales Moderado derrame pleural derecho y de leve cuantía a izquierda. Corazón de tamaño normal. Pericardio sin alteración. Grandes vasos mediastínicos de trayecto y calibre conservados. Placas de ateroma aorticas principalmente no calcificadas, una de ellas ulcerada en la aorta descendente. Adenopatía paratraqueal inferior derecha de 19 mm, otros linfonodos mediastínicos menores de 10 mm paratraqueales superiores derechos e hiliares bilaterales. El esqueleto torácico no se observan lesiones óseas destructivas. Espondilosis dorsal. Tiroides aumentada de tamaño, con nódulo hipodenso derecho de 14 mm.

IMPRESIÓN DIAGNÓSTICA:
Masa de aspecto neoplásico en el lóbulo superior derecho con extensión hiliar hasta el nivel de la carina, según lo descrito, de centro hipodenso, que puede corresponder a necrosis tumoral o a infección. Adenopatía paratraqueal derecha. Signos de linfangitis del pulmón derecho, que puede ser neoplásica u obstructiva. Focos de vidrio esmerilado en el lóbulo superior izquierdo, de naturaleza indeterminada. Derrame pleural bilateral mayor a derecha. Enfisema pulmonar. Ateromatosis aórtica. Bocio nodular.